Informe de TC de tórax

Descripción de hallazgos:
Árbol traqueo-bronquial principal permeable. Pulmón derecho disminuido de volumen principalmente a nivel del lóbulo medio, el que presenta algunas bronquiectasias cilíndricas y fenómenos de impactación mucosa, así como también en la língula. Pequeño foco de condensación periférico en el lóbulo medio, persistente del 2015. Opacidades en banda residuales en lóbulo medio, sin cambios significativos respecto a examen previo. Micronodulos centrolobulillares en el segmento posterior del LSD, asociado a fenómenos de impactación mucosa de la vía aérea periférica. No se observa nódulos sospechosos. No se observa derrame pleural. Algunas calcificaciones pleurales posteriores bilaterales. Pericardio sin alteraciones. Cámaras cardiacas de tamaño conservado, con relación VD/VI < 1. Grandes vasos mediastínicos de trayecto y calibre normales. Tronco de arteria pulmonar mide 26 mm. Leve ateromatosis aortica. Defecto de llene central endoluminal, que compromete ramas segmentarias basal lateral y y basal anteromedial del lóbulo inferior izquierdo y subsegmentario lingular inferior, compatible con trombos. No se observa linfonodos mediastínicos aumentados de tamaño. Esqueleto torácico sin lesiones. Nódulos tiroideos hipodensos bilaterales.

Impresión diagnóstica:
Tromboembolismo pulmonar segmentario izquierdo, sin signos de sobrecarga ventricular derecha. Foco de bronquiolitis infecciosa en LSD, sin cambios. Bronquiectasias y focos de relleno alveolar en língula y lóbulo medio. Ateromatosis aortica leve. Nódulos tiroideos bilaterales.